TC de tórax

Hallazgos:
Árbol traqueo bronquial principal permeable. En el parénquima pulmonar no observo nódulos, signos de compromiso intersticial ni áreas de condensación parenquimatosa. No observo derrame pleural. Corazón de tamaño normal. No observo adenopatías mediastínicas. Aorta y arteria pulmonar de calibre conservado. Ateromatosis leve del arco aórtico.

Impresión diagnóstica:
Examen sin evidencias de diseminación intratorácica, de su enfermedad de base.